Tomografía computada de tórax

Hallazgos:
Múltiples imágenes sólidas sésiles y polipoideas en cuerdas vocales, laringe y tráquea (en número mayor a 10), la mayor de ellas dependiente de la pared anterolateral derecha del tercio proximal de la tráquea, a 15 mm del cartílago cricoides, mide 12 mm de diámetro mayor y ocupa aproximadamente un 40% del área de sección trasnsversal de la tráquea. La lesión más caudal se observa la pared posterior del tercio inferior de la tráquea, 20 mm por sobre la carina. Árbol traqueo-bronquial distal a la carina sin lesiones, permeable. Atelectasias subsegmentarias en lóbulos inferiores, lóbulo medio y língula. Opacidades en vidrio esmerilado y pequeñas áreas de relleno alveolar en el segmento posterior del lóbulo superior derecho, segmento anterior del lóbulo superior izquierdo y en lóbulos inferiores. Nódulo de 3 mm en el segmento superior del lóbulo inferior derecho (imagen 81). Nódulo subsólido de 7 mm en el segmento basal anterior del lóbulo inferior derecho (imagen 91). Pequeños focos de enfisema centrolobulillar en el segmento superior del lóbulo inferior derecho. Superficies pleurales y pericardio sin alteraciones. Corazón de tamaño normal. Grandes vasos mediastínicos de trayecto y calibre normales. Ateromatosis cálcica aórtica. No se observan linfonodos mediastínicos aumentados de tamaño. Esqueleto sin lesiones destructivas. Imágenes nodulares tiroideas hipodensas de hasta 8 mm. Hernia diafragmática posterior derecha con contenido adiposo. Quistes hepáticos de aspecto simple.

Impresión diagnóstica:
Hallazgos compatibles con papilomatosis laringotraqueal según lo descrito. Opacidades en vidrio esmerilado y pequeñas áreas de relleno alveolar bilaterales, posiblemente de origen inflamatorio. Nódulos pulmonares derechos de aspecto indeterminado. Mínimo enfisema pulmonar. Ateromatosis aórtica. Nódulos tiroideos.